Informe de TC de tórax
Hallazgos: Examen limitado por artefacto de movimiento respiratorio. Tráquea y bronquios derechos permeables. Bronquio traqueal para el lóbulo superior derecho, como variante anatómica. Gran masa hiliar izquierda, de bordes lobulados, presenta captación de contraste heterogénea, principalmente periférica, con áreas hipodensas en el centro sugerentes de necrosis, compromete casi la totalidad del lóbulo superior izquierdo, amputando las estructuras broncovasculares además se extiende al lóbulo inferior aparentemente infiltrando el bronquio lobar respectivo, hasta el inicio de la bifurcación segmentaria, sin obliterarlo y también extiende al mediastino visceral. También infiltra el pericardio y el tejido adiposo extrapleural adyacentes y se insinúa en el lumen de la aurícula izquierda a través de las venas pulmonares. Nódulo sólido en el segmento ápico-posterior del LSI, de 7 mm (imagen 52). En el segmento apical del lóbulo superior derecho se observa una opacidad nodular que mide 15 mm en su eje mayor (imagen 91). Moderado enfisema pulmonar centrolobulillar. No se observa derrame pleural. Adenopatías con realce similar a la lesión del lóbulo superior izquierdo en grupos supraclavicular, paraaórtico, prevascular izquierdo y mamario interno izquierdo de hasta 14 mm. Pequeña adenopatía retropectoral izquierda de 6 mm. Corazón de tamaño normal. Leve cantidad de líquido pericárdico. Cambios degenerativos en columna vertebral. No se observa lesiones óseas infiltrativas.
Impresión diagnóstica: Masa pulmonar izquierda de aspecto neoplásico, según lo descrito, asociada a adenopatías supraclaviculares, mediastínicas y en cadena mamaria interna izquierdas. Nódulo pulmonar apical izquierdo y opacidad focal del lóbulo superior derecho, de naturaleza determinada. Enfisema pulmonar.